Informe de TC de tórax
Descripción de hallazgos: Árbol tráqueo-bronquial principal permeable. Pulmones bien insuflados. Discreto engrosamiento del intersticio peribroncovascular y de septos interlobulillares. Tenues opacidades focales en vidrio esmerilado en ambos lóbulos superiores. Enfisema centrolobulillar bilateral. No se observa derrame pleural. Algunos linfonodos mediastínicos paratraqueales y subcarinales aumentados de tamaño, el mayor mide 15 mm. Corazón de tamaño normal. Derrame pericárdico de escasa cuantía. Grandes vasos mediastínicos de trayecto y calibre normal. Placas de ateroma con algunas calcificaciones en aorta. Catéter venoso central subclavio izquierdo con extremo en vena cava superior.
Impresión diagnóstica: Signos de edema intersticial leve. Tenues densidades focales en vidrio esmerilado en lóbulos superiores. Si bien pueden corresponder a edema alveolar inicial, no se puede descartar una causa inflamatoria. Adenopatías mediastínicas. Enfisema leve. Ateromatosis aórtica.